TC de tórax
Hallazgos: Leve artefacto por movimiento respiratorio, especialmente hacia las bases, con que degrada la calidad del estudio. Árbol traqueo-bronquial principal permeable. Bronquiolectasia aislada en el segmento basal posterior del lóbulo inferior derecho, con algunos fenómenos de impactación mucosa y pequeños broncolitos distales. Pulmones adecuadamente insuflados, sin imágenes de condensación ni nódulos sospechosos. No se observa áreas de fibrosis. Superficies pleurales y pericardio sin alteraciones. Corazón de tamaño normal. Grandes vasos mediastínicos de calibre normales. No se observa linfonodos mediastínicos mayores de 10 mm de diámetro. Esqueleto torácico sin lesiones traumáticas evidentes. Focos de esclerosis en el cuarto arco costal anterior derecho, inespecífico. Adenopatías axilares y retropectorales derechas de hasta 21 mm. Colelitiasis.
Impresión: Adenopatías axilares y retropectorales derechas, inespecíficas. Colelitiasis.